Tomografía computada de tórax
Descripción de hallazgos: Árbol traqueo-bronquial principal permeable, con algunas secreciones en el tercio superior de la tráquea. Atelectasia subsegmentaria en el LII. Extenso compromiso difuso de los campos pulmonares, caracterizado por vidrio esmerilado y focos de condensación , de predominio central, con respeto subpleural. Superficies pleurales y pericardio sin alteraciones. Corazón de tamaño normal. Grandes vasos mediastínicos de trayecto y calibre normales. No se observa linfonodos mediastínicos mayores de 10 mm en su diámetro menor. Esqueleto torácico sin lesiones traumáticas ni infiltrativas evidentes.
Impresión diagnóstica: Hallazgos compatibles con extensas neumonía multifocal. Considerar germen oportunista.